Informe de TC de tórax
Hallazgos: Árbol traqueo-bronquial principal permeable. Bronquiectasias cilíndricas pequeñas en los lóbulos inferiores. Focos tenues de vidrio esmerilado en los segmentos basales de los lóbulos inferiores, mayores a izquierda. Dos nódulos pulmonares adyacentes de 7 y 5 mm en el segmento basal posterior del LID (imagen 179). Pleura sin alteraciones. Corazón de tamaño normal. Pericardio sin alteraciones. Grandes vasos mediastínicos de trayecto y calibre normales. Calcificaciones en aorta y subclavia derecha. No se observa linfonodos mediastínicos aumentados de tamaño. Esqueleto torácico sin lesiones infiltrativas.
Impresión: Bronquiectasias en lóbulos inferiores. Focos de vidrio esmerilado en lóbulos inferiores, de aspecto inflamatorio - infeccioso. Pequeños nódulos pulmonares del lóbulo inferior derecho, de naturaleza indeterminada.